TC DE TÓRAX
DESCRIPCIÓN DE HALLAZGOS: Artefacto de movimiento. Árbol traqueo-bronquial principal permeable. Bronquio traqueal derecho hacia lóbulo superior de calibre conservado. Divertículos traqueales. Pulmones adecuadamente insuflados, sin imágenes de condensación ni nódulos. Superficies pleurales y pericardio sin alteraciones. Corazón de tamaño normal. Aorta torácica y arteria pulmonar de calibre conservado. Vena cava izquierda persistente con ausencia tronco venoso braquiocefálico izquierdo. No se observan linfonodos mediastínicos aumentados de tamaño. Esqueleto torácico sin lesiones traumáticas ni infiltrativas evidentes. Esófago dilatado y lateralizado hacia derecha en la mitad superior del tórax y región cervical inferior derecha. Fusión parcial de las costillas C4-C5 a derecha.
IMPRESIÓN: Examen sin evidencia de diseminación secundaria.